Hallazgos: Artefacto de movimiento respiratorio. Vía aérea principal permeable. Tubo traqueal a 29 mm de la carina. Atelectasia subtotal de ambos lóbulos inferiores. No se observa imágenes de condensación ni nódulos sospechosos. Leve a moderado derrame pleural bilateral. Corazón de tamaño normal. No se observa derrame pericárdico. Grandes vasos mediastínicos permeables, de calibre normal. El tronco de la arteria pulmonar mide 28 mm. Adenopatía interlobar derecha de 11 mm y paracardíacas bilaterales de hasta 7 mm. No se observa lesiones óseas traumáticas ni destructivas en el esqueleto torácico. Tres catéteres yugulares, uno a derecha con su extremo distal en vena braquiocefálica derecha, el otro yugular derecho y el izquierdo con extremo distal en vena cava superior. Sonda enteral con extremo distal infradiafragmático.
Impresión: Leve a moderado derrame pleural bilateral, asociado a atelectasia casi total de lóbulos inferiores. Pequeñas adenopatías interlobar derecha y paracardíacas bilaterales.